Descripción de hallazgos: Árbol traqueo-bronquial principal permeable. Múltiples nódulos sólidos subpleurales y en el espesor del parénquima pulmonar de distribución difusa y aleatoria, que hacia la base pulmonar izquierda forman un conglomerado, en su conjunto que mide 48 x 21 mm en el plano axial, sugerente de de implantes secundarios. No se observa derrame pleural ni pericárdico. Corazón de tamaño normal. Grandes vasos mediastínicos de trayecto y calibre normales. Adenopatías paraaórticas e hiliares bilaterales Múltiples lesiones hiperdensas redondeadas, escapulares y vertebrales, algunas con componente hipodenso asociado, sugerente de implantes secundarios. Catéter con reservorio de quimioterapia, con extremo distal en vena cava superior.
Impresión: Múltiples nódulos pulmonares asociado a lesiones óseas vertebrales y escapulares y adenopatías mediastínicas e hiliares bilaterales, hallazgos compatibles con compromiso neoplásico secundario.